TC de tórax
Hallazgos: Tráquea y bronquios principales permeables. Atelectasia del lóbulo inferior izquierdo, asociado a leve derrame y engrosamiento pleural y material hiperdenso por pleurodesis, de similares características que en estudio previo. Nódulo menor de 2 mm en segmento basal lateral derecho, sin cambios. Leve enfisema centrolobulillar predominantemente en lóbulos superiores, sin cambios. Calcificaciones parietales aórticas y de arterias coronarias. Aneurisma del istmo aórtico sin variaciones. Corazón de tamaño normal. No se observa derrame pericárdico. Linfonodos mediastínicos, sin cambios. Estructura ósea sin hallazgos relevantes.
Impresión: Atelectasia del lóbulo inferior izquierdo, sin cambios significativos. Leve derrame pleural izquierdo, asociado a signos de pleurodesis, sin variaciones. Leve enfisema pulmonar. Pequeño nódulo pulmonar derecho, sin cambios. Ateromatosis aorto-coronaria. Aneurisma del istmo aórtico sin variaciones.